Hallazgos:
Vía aérea principal permeable. Bronquiectasias cilíndricas en el segmento anterior del lóbulo superior derecho, lóbulo medio y língula, sin cambios. No se observa focos de condensación. Persiste tenue opacidad en vidrio esmerilado peribroncovascular en el LM, sin cambios. Pequeño nódulo sólido de 4 mm en el segmento posterior del LSD, estable (imagen 139). No han aparecido nuevos nódulos. Superficies pleurales y pericardio sin alteraciones. Corazón de tamaño aumentado con leve dilatación del ventrículo derecho. Ateromatosis cálcica en arterias coronarias. Pequeña calcificación de la válvula aórtica. Grandes vasos mediastínicos de trayecto y calibre normal. Placas de ateroma en arco aórtico, aorta descendente y origen de arteria subclavia izquierda algunas de superficie irregular en el arco. No se observa adenopatías mediastínicas ni hiliares. Esófago - entero anastomosis ascendida al tórax. Esqueleto torácico sin lesiones traumáticas ni infiltrativas evidentes. Reservorio de quimioterapia en región pectoral derecha, con extremo distal de su catéter en vena cava superior.

Impresión:
Opacidad en vidrio esmerilado en LM estable. Resto del estudio sin cambios significativos.